Informe de TC de tórax
Descripción de hallazgos: Tráquea y bronquios principales permeables. Parénquima pulmonar de estructura normal sin focos de condensación ni nódulos pulmonares mayores de 3 mm. Se observa una banda atelectásica en la língula. En el segmento lateral y posterior del lóbulo inferior derecho se observan atelectasias subsegmentarias. No se observa derrame pleural. Grandes vasos de trayecto normal. La aorta ascendente mide 32 mm. y la aorta descendente 25 mm. El tronco de la arteria pulmonar mide 24 mm. Corazón de tamaño normal. Pericardio sin alteraciones. Aorta torácica con algunos ateromas calcificados en su pared. Linfonodos mediastínicos, hiliares y parietales normales. Espondilosis dorsal. Calcificaciones en mama derecha.
Impresión: Atelectasias subsegmentarias Ateromatosis aórtica.